TC de tórax

Hallazgos:
Vía área principal permeable. Pulmones de arquitectura conservada, sin condensaciones. Pequeños nódulos calcificados de aspecto benigno en el lobulo medio y lóbulo superior izquierdo. Superficies pleurales y pericárdicas sin alteraciones. Corazón de tamaño normal. Grandes vasos de calibre y trayecto normal. No se observan adenopatías. Linfonodos axilares bilaterales. Esqueleto óseo sin lesiones destructivas.

Impresión diagnóstica:
Sin evidencias de diseminación intratorácica de su enfermedad de base